TC de tórax

Descripción de hallazgos:
Artefacto de movimiento respiratorio. Tráquea y bronquios principales permeables. Bronquiectasias quísticas en el segmento apicoposterior del lóbulo superior izquierdo y algunas bronquiolectasias por tracción del segmento basal posterior derecho. Pequeño quiste aéreo de pared fina en el segmento basal lateral del lóbulo inferior derecho de 7 mm. No se identifican imágenes de condensación. Bandas parenquimatosas basales posteriores derechas de aspecto atelectásico. No se observa panal. Dos pequeños nódulos pulmonares sólidos de 3 mm en el segmento posterior de lóbulo superior derecho (imagen 87) y otro en el segmento basal anteromedial del lóbulo inferior izquierdo (imagen 126), inespecíficos. No se identifican otros nódulos pulmonares mayores de 3 mm. Grandes vasos mediastínicos de calibre y trayecto conservados. Leve cantidad de placas parietales calcificadas en aorta y vasos supraaórticos. Superficies pleurales y pericardio sin alteraciones. Corazón de tamaño normal. Calcificaciones en vasos coronarios. No se identifican linfonodos mediastínicos aumentados de tamaño. Esqueleto torácico sin lesiones de aspecto destructivo evidentes. Cambios degenerativos en columna dorsal. Hernia hiatal. Catéter venoso con reservorio en región pectoral izquierda, con extremo distal del catéter en segmento distal del tronco venoso braquiocefálico.

Impresión diagnóstica:
Estudio sin hallazgos sugerentes de enfermedad pulmonar difusa. Atelectasias segmentarias basales derechas. Bronquiectasias izquierdas. Pequeños nódulos pulmonares, inespecíficos. Ateromatosis aortocoronaria y de vasos supraaórticos. Hernia hiatal.